Hallazgos: Árbol traqueo-bronquial principal permeable. Pulmones adecuadamente insuflados, sin imágenes de condensación. Se observa patrón micronodular al azar bilateral y difuso, asociado a pequeñas imágenes nodulares en vidrio esmerilado de hasta 6 mm y un nódulo sólido poligonal de 7 mm en el segmento superior de LID. Áreas focales de bronquiolectasias de pared engrosada en el segmento apicoposterior y anterior del LSI. Bronquiectasia cilindrica en LID. Superficies pleurales y pericardio sin alteraciones. Corazón de tamaño normal. Grandes vasos mediastínicos de trayecto y calibre normales. Se observan adenopatias yugulares inferiores, supraclaviculares izquierdas, paratraqueales, paravertebrales, y axilares izquierdas de hasta 18 mm, algunas de las cuale presentan centro hipodenso, compatible con necrosis. Esqueleto torácico sin lesiones.
Impresión diagnóstica: Patrón micronodular miliar en el parénquima pulmonar, sugerente de infección TBC. Adenopatías cervicales inferiores y mediastinicas, algunas necróticas